Informe de TC de tórax
Hallazgos: Examen técnicamente adecuado, con buena opacificación de la arteria pulmonar y sus ramas. No se observan defectos de llene en el árbol arterial pulmonar compatibles con trombos. Tronco de la arteria pulmonar de 31 mm de diámetro. Cámaras cardiacas de tamaño conservado, con relación VD/VI < 1. Corazón en límite normal-alto. Grandes vasos mediastínicos sin alteraciones. Linfonodo pretraqueal superior derecho de 11 mm en su eje corto. No se observa derrame pericárdico. Derrame pleural bilateral de leve cuantía, mayor a derecha. Árbol traqueo-bronquial principal permeable. Pulmones poco insuflados, con imágenes en vidrio esmerilado en segmentos basales bilaterales, asociado a engrosamiento septal interlobulillar bilateral. No se observan nódulos mayores a 6 mm. Atelectasias basales bilaterales. Esqueleto torácico sin lesiones.
Impresión: Examen negativo para TEP. Hallazgos sugerentes de congestión pulmonar. Dilatación de arteria pulmonar. Adenopatía paratraqueal de aspecto inespecífico.